TC de tórax

Hallazgos:
Árbol traqueo-bronquial principal permeable. No se identifica focos de condensación. Se observan los nódulos pulmonares de 3 mm en el segmento apical del LSD y en el segmento basal lateral del lóbulo inferior izquierdo, ya descritos en estudios previos, los cuales mantienen similar tamaño, sin cambios. No han aparecido nuevos nódulos. Superficies pleurales y pericardio sin alteraciones. Corazón de tamaño normal. Grandes vasos mediastínicos de trayecto y calibre normales. No se observa linfonodos mediastínicos aumentados de tamaño. Esqueleto torácico sin lesiones traumáticas ni infiltrativas evidentes.

Impresión:
Pequeños nódulos pulmonares bilaterales, sin cambios respecto a estudio previo.